Hallazgos:
Enfisema pulmonar centro lobulillar y paraseptal mayor en las regiones superiores de ambos pulmones con bulas de hasta 2,5 cm. de diámetro. En ambos pulmones se observan varios nódulos calcificados, algunos de ellos completamente y otros con calcificación central con aspecto de secuela de lesiones granulomatosas. En el lóbulo superior derecho se visualizan tres nódulos no calcificados ubicados en el segmento apical, el mayor de ellos de 8 mm. En el segmento ápico posterior del lóbulo superior izquierdo se observa una imagen nodular ovoidea de 2 cm., que pareciera estar dividida en dos partes, con contenido aéreo, y que se relaciona íntimamente con algunos bronquios adyacentes. No se observan focos de condensación pulmonar. Bandas atelectásicas basales bilaterales. Superficies pleurales normales, sin derrame. Grandes vasos de configuración y calibre conservado. Corazón de tamaño normal. No se observan linfonodos hiliares o mediastínicos aumentados de tamaño. Glándulas suprarrenales normales.

Impresión:
Enfisema pulmonar. Nódulos pulmonares bilaterales parcial o totalmente calcificados compatibles con granulomas. Pequeños nódulos pulmonares derechos de naturaleza indeterminada. Lesión nodular cavitada en el lóbulo superior izquierdo que plantea el diagnostico diferencial entre TBC y neoplasia pulmonar.